Informe de TC de tórax

Antecedentes:
Vasculitis. Control. Se dispone de tomografía del 3 de enero de 2018 para comparar

Descripción de hallazgos:
Secuelas de trombosis venosa en troncos venosos braquiocefálicos y vena cava superior con importante estenosis de estas venas y extensa circulación colateral por la pared torácica y el mediastino. Venas axilares y subclavias permeables. Trombosis de las venas yugulares con circulación colateral también en la región cervical. En el territorio vascular pulmonar no se observan defectos de llene que sugieran trombos. El tronco de la arteria pulmonar de calibre conservado, mide 24 mm. No hay evidencia de dilatación vascular pulmonar. Aorta torácica de trayecto y calibre normal, sin engrosamientos parietales. Troncos supraaórticos permeables y de calibre conservado. Linfonodos hiliares y mediastínicos de tamaño normal. Corazón de tamaño normal. Tráquea y bronquios permeables. No se observan focos de condensación o nódulos. Superficies pleurales normales.

Impresión:
Secuelas de trombosis de troncos venosos braquiocefálicos, venas yugulares y vena cava superior con importante estenosis. Extensa circulación colateral por la pared torácica y el mediastino. No se observan signos inflamatorios vasculares.